Descripción de hallazgos: Examen técnicamente adecuado, con buena opacificación de la arteria pulmonar y sus ramas. No se observan defectos de llene en el árbol arterial pulmonar compatibles con trombos. Tronco de la arteria pulmonar de 27 mm de diámetro. Cámaras cardiacas de tamaño conservado, con relación VD/VI < 1. Grandes vasos mediastínicos sin alteraciones. Como variante anatómica se identifica a la arteria carótida izquierda que nace de la arteria braquiocefálica. No se observan linfonodos mediastínicos aumentados de tamaño. Superficies pleurales y pericardio sin alteraciones. Árbol traqueo-bronquial principal permeable. Imágenes de aspecto cicatricial en el segmento apicoposterior del lóbulo superior izquierdo, posiblemente en contexto de radioterapia. Pequeño nódulo en vidrio esmerilado de 4 mm en el segmento basal lateral del lóbulo inferior izquierdo (imagen 177). Cambios degenerativos de la columna dorsal. Imagen hiperdensa de 4 mm en el cuerpo vertebral del 1, inespecífica. Nódulo parcialmente calcificado en lóbulo tiroideo izquierdo. Incidentalmente en la región epigástrica se identifica una hernia con un anillo de 50 mm y que contiene parte del cuerpo y antro gástrico y tejido adiposo.
Impresión diagnóstica: Examen sin evidencias de tromboembolismo pulmonar. Nódulo pulmonar en vidrio esmerilado en lóbulo inferior izquierdo, inespecífico. Nódulo tiroideo izquierdo. Hernia de la región epigástrica, sin signos de complicación